Informe de TC de tórax
Descripción de hallazgos: Tráquea y bronquios principales permeables. Persisten los múltiples nódulos pulmonares bilaterales, el nódulo del segmento anterior del lóbulo superior izquierdo, persiste de 4 mm (imagen 58). El nódulo del segmento apico posterior del lóbulo superior izquierdo, persiste en 12 mm (imagen 69). Así mismo persiste la lesión primaria correspondiente a engrosamiento neoplásico de esófago distal, que presenta una prótesis en su interior, y las adenopatías peri esofágicas, entre ellas, una que mide 10 mm (imagen 118). No se ha agregado nuevas lesiones.
Impresión diagnóstica: Control de neoplasia diseminada, que no muestra cambios significativos.